TC de tórax

Hallazgos:
Arbol traqueobronquial principal permeable, sin lesiones endoluminales. Respecto al estudio previo ha aparecido un compromiso pulmonar difuso caracterizado por áreas parcheadas de aumento de la densidad en vidrio esmerilado asociadas a engrosamiento septal. Persisten áreas de fibrosis cortical, bronquiolectasias por tracción sin variación. No se observan nódulos pulmonares ni áreas de consolidación. Hay algunas impactaciones mucosas en bronquios subsegmentarios del lóbulo inferior derecho. La aorta torácica de calibre y trayecto normal sin alteraciones parietales. El tronco de la arteria pulmonar mide 23 mm, el defecto de llene que se visualizaba en estudio previo a nivel de la rama basal lateral del lóbulo inferior derecho se ha recanalizado. No observo áreas de infarto pulmonar. El corazón es de tamaño normal, no hay alteraciones pericárdicas. Adenopatías mediastínicas paratraqueales inferiores, estables respecto a examen previo. Esófago torácico de características normales. No hay derrame pleural ni pericárdico. No observo alteraciones óseas.

Impresión diagnóstica:
Compromiso pulmonar difuso de reciente aparición caracterizado por áreas parcheadas de aumento de la densidad en vidrio esmerilado, plantean entre los diagnósticos diferenciales proceso infeccioso (¿viral?), reacción a drogas. Recanalización del trombo segmentario del lóbulo inferior derecho. Escasa fibrosis cortical, estable.